Informe de TC de tórax
Descripción de hallazgos: Árbol tráqueo-bronquial principal permeable. Grandes vasos mediastínicos de trayecto y calibre normal. El tronco de la arteria pulmonar mide 24 mm, la aorta ascendente 31mm y descendente 23 mm. Pulmones bien insuflados, sin imágenes de condensación. Nódulo de 4 mm calcificado en el lóbulo inferior derecho. No hay otros nódulos mayores a 2 mm. No se observa derrame pleural. No se observa linfonodos mediastínicos aumentados de tamaño. Corazón de tamaño normal. Esqueleto óseo torácico sin lesiones destructivas.
Impresión: Examen sin hallazgos de significado patológico.